Tomografía computada de tórax

Descripción de hallazgos:
Tráquea y bronquios principales permeables. Parénquima pulmonar de volumen y arquitectura normales. Leve dilataciones bronquiectásicas en lóbulo medio y lóbulo inferior izquierdo. Persisten múltiples nódulos pulmonares en similar número con respecto a estudio previo, el de mayor tamaño ubicado en lóbulo inferior derecho, el cual mide aproximadamente 11 mm. No se observa nuevo nódulos. En imágenes del abdomen superior se observa disminución de la densidad del hígado y múltiples quistes hepáticos.

Impresión:
Nódulos pulmonares, que no presentan variaciones significativas con respecto a estudio previo, el de mayor tamaño ubicado en lóbulo inferior derecho, se sugiere controlar con tomografía en un año. Bronquiectasias bilaterales. Esteatosis hepática difusa.